HALLAZGOS: Tráquea y bronquios principales permeables. Discreto aumento de grosor de las paredes bronquiales y algunas imagenes de impactación mucosa en bronquios subsegmentarios. No se identifican focos de condensación. Nódulo sólido bien definido, ovalado, de 4 mm (imagen 211). Otros nódulos pulmonares completamente calcificados, de aspecto benigno a derecha. Linfonodo intrapulmonar en el plano de la cisura mayor a izquierda (imagen 170). No se identifica derrame pleural ni pericárdico. Corazón de tamaño conservado. Grandes vasos mediastínicos permeables y de calibre conservado. No identifico linfonodos mediastínicos, hiliares o axilares aumentados de tamaño. No se observan lesiones óseas traumáticas ni infiltrativas.
IMPRESIÓN: Patología de la vía aérea caracterizada por engrosamiento parietal e imagenes de impactación mucosa bronquial. Pequeño nodulo pulmonar inespecífico en LM.